Descripción de hallazgos:
Árbol traqueo bronquial principal permeable. Esófago dilatado. Parénquima pulmonar de estructura normal, sin focos de condensación. Nódulo bien delimitado de 4 mm en segmento anterior de LSD. Superficies pleurales sin alteraciones. No se observa derrame pleural. Grandes vasos mediastínicos sin alteraciones. Corazón de tamaño normal. Pericardio sin alteraciones. Linfonodos mediastínicos de tamaño normal. Linfonodo paracardiaco levemente aumentado de tamaño. Esófago moderadamente distendido con gas y leve cantidad de líquido.

Impresión:
Nódulo pulmonar derecho de naturaleza indeterminada.